Hallazgos: Cáncer de ampolla de Vater. No se cuenta con tomografías previas. Hallazgos. Vía aérea principal permeable. No se observa focos de condensación ni nódulos pulmonares, tampoco derrame pleural. Hernia diafragmática izquierda posterior con contenido adiposo. Grandes vasos mediastínicos permeables y de calibre conservado. Corazón de tamaño normal, no se observa derrame pericárdico. Tampoco adenopatías. Sin lesiones óseas de carácter agresivo.
Impresión diagnóstica: Sin evidencia de diseminación torácica.